Hallazgos: Examen técnicamente adecuado, con buena opacificación de la arteria pulmonar y sus ramas. No se observan defectos de llene en el árbol arterial pulmonar compatibles con trombos. Tronco de la arteria pulmonar de 28 mm de diámetro. Relación VD/VI < 1. Ambos valores en rango normal. Aorta ascendente aumentada de calibre, mide 48 mm. Aorta descendente mide 30 mm. Calcificaciones parietales aórticas. En el segmento proximal del tronco arterial braquiocefálico se identifican dos ulceras ateroesclótica penetrantes , de 4 y 3 mm. y otra pequeña en arco aortico. Los demás troncos supraaórticos no presentan alteración. No se observan linfonodos mediastínicos aumentados de tamaño. Corazón de tamaño limite alto. Superficies pleurales y pericardio sin alteraciones. Árbol traqueo-bronquial principal permeable. Pulmones adecuadamente insuflados, sin imágenes de condensación ni nódulos. Esqueleto torácico sin lesiones.
Impresión: Ulceras ateroescleróticsa penetrantes en el origen del tronco arterial braquicefálico y otra pequeña en arco aortico. Dilatación aneurismática de la aorta ascendente. Ateromatosis cálcica aórtica.